TC de tórax
Hallazgos: Vía aérea central permeable. No se observa focos de condensación ni nódulos sospechosos. Trazas de enfisema centroacinar. Superficies pleurales sin alteraciones. Corazón de tamaño normal. No se observa derrame pericárdico. Calcificaciones de arterias coronarias y en el plano valvular aórtico. Grandes vasos mediastínicos de trayecto calibre normales. Placas de ateroma parcialmente calcificadas en arco aórtico y troncos supraaórticos. No se observa adenopatías mediastínicas, hiliares ni axilares. Cambios degenerativos multisegmentarios de la columna cervical y dorsolumbar. No se observa lesiones óseas destructivas. Pequeños nódulos hipodensos tiroideos.
Impresión: Examen sin evidencia de diseminación torácica. Ateromatosis aortocoronaria y de troncos supraaórticos. Mínimo enfisema pulmonar. Pequeños nódulos tiroideos.